Informe de TC de tórax

Hallazgos:
Contraste subóptimo de la arteria pulmonar y artefacto por movimiento cardíaco. En estas condiciones, no se observa trombos en sus ramas principales. Tronco arterial pulmonar levemente aumentado de calibre, mide 31 mm. Cámaras cardíacas de tamaño normal, sin trombos. No se observa derrame pericárdico. Aorta torácica de calibre conservado. Linfonodos mediastínicos de tamaño normal. No se observa colecciones mediastínicas. Pequeña hernia hiatal por deslizamiento. Algunas varices periesofágicas. No se observa derrame pleural. Vía aérea principal permeable. No se observa focos de condensación ni nódulos pulmonares sospechosos. Esqueleto torácico sin lesiones de tipo agresivo. Signos de daño hepático crónico, con elementos de hipertensión portal, caracterizados por esplenomegalia, moderada a severa ascitis y colaterales portosistémicas.

Impresión diagnóstica:
Sin evidencias de tromboembolismo pulmonar. Leve dilatación de la arteria pulmonar. Hernia hiatal.